Hallazgos: Placas de ateroma en la pared aórtica Hematoma intramural de la aorta descendente se ha reabsorbido. Persiste la disección desde aorta supradiafragmática a la altura de D10 hasta 32 mm bajo el origen de las arterias renales. Se ha trombosado parte del lumen falso en la región proximal de la disección. Máximo diámetro áortico de 35 mm. Tronco celiaco, arteria mesentérica superior y arteria renal izquierda nacen de la luz verdadera. Arteria renal derecha se origina del lumen falso. Persiste hipoperfusión precoz renal derecha. Medidas (mm) Anillo valvular 22 Porción sinusal 34 Union sinotubular 28 Aorta ascendente proximal 37 Aorta ascendente distal 35 Arco transverso 32 Cayado distal 30 Istmo 33 Aorta descendente medio 28 Aorta supradiafragmática 27 Aorta infradiafragmática 35 Aorta a nivel de tronco celiaco 35 Aorta a nivel de AMS 34 Aorta nivel renal 33 Arteria renal derecha 7 Arteria renal izquierda 7 Aorta infrarrenal 26 No se observan cambios significativos al comparar con estudio anterior.
Impresión: Control de hematoma intramural de la aorta descendente con transformación a disección tipo B de Stanford a nivel supradiafragmático que demuestra resolución del hematoma intramural de la aorta torácica y trombosis parcial del lumen falso en su región superior. Hipoperfusión renal derecha.